TC DE TÓRAX
HALLAZGOS: Árbol tráqueo-bronquial principal permeable. Pulmones adecuadamente insuflados Nódulos pulmonares bilaterales, de similar ubicación y tamaño que en examen de Septiembre de 2015, no superan los 5 mm. Tenues opacidades centrolobulillares en ambos lóbulos inferiores, mayores a derecha, sin cambios significativos. Grandes vasos mediastínicos de calibre y trayecto conservado. No se observan linfonodos mediastínicos mayores de 10 mm de diámetro menor. Escaso remanente tímico en mediastino anterior. Lesión hipodensa hepática de 15 mm en el segmento IV, sin cambios.
IMPRESIÓN: Pequeños nódulos pulmonares de comportamiento benigno (estables en más de dos años de control). Tenues densidades centrolobulillares en lóbulos inferiores compatibles con enfermedad de la vía aérea pequeña.